Tomografía computada de tórax

Hallazgos:
Árbol tráqueo-bronquial principal permeable. Grandes vasos mediastínicos de trayecto y calibre normal. Pulmones bien insuflados, sin sombras de condensación. Nódulo subpleural de 2 mm en el segmento basal anteromedial del lobulo inferior izquierdo. Escasas imágenes de enfisema. Finas bandas atelectasicas en la base pulmonar derecha. No se observa derrame pleural. No se observa linfonodos mediastínicos aumentados de tamaño. Adenopatía hiliar derecha de 9 mm de diámetro. Corazón de tamaño normal. Fractura con callo óseo en el arco anterior de la séptima costilla izquierda. Imagen sospechosa de lesión lítica en la quinta costilla derecha, de 3 mm

Impresión:
Pequeño nódulo pulmonar subpleural de naturaleza indeterminada. Adenopatía hiliar derecha. Dudosa lesión lítica costal derecha.